Descripción de hallazgos:
Tráquea y bronquios permeables, de calibre normal. Moderado derrame pleural derecho loculado, con engrosamiento de contorno liso de las hojas pleurales. No se visualizan engrosamientos nodulares. Condensación atelectásica en el lóbulo inferior derecho, asociado al derrame. Grandes vasos de trayecto y calibre conservado. Corazón de tamaño normal. Pericardio sin alteraciones. Linfonodos mediastínicos levemente aumentados de tamaño. Adenopatías en la cadena mamaria derecha de hasta 12 mm de diámetro.

Impresión diagnóstica:
Derrame pleural derecho loculado, que puede corresponder a un empiema o una neoplasia pleural.